Hallazgos: Tráquea y bronquios permeables y de calibre normal. En el segmento ántero-medial del lóbulo inferior derecho se observa un nódulo no calcificado de 6 mm de diámetro. Nódulo de 3 mm en el segmento lateral del lóbulo inferior izquierdo. No se observa focos de condensación. Superficies pleurales normales. Grandes vasos de configuración y calibre conservado. Corazón de tamaño normal. No se observa linfonodos hiliares o mediastínicos aumentados de tamaño. Glándulas suprarrenales normales.
Impresión: Nódulos pulmonares en lóbulos inferiores de aspecto tomográfico indeterminado.